TC de tórax
Descripción de hallazgos: En el parénquima pulmonar se observan varios nódulos, en mayor número a derecha, el mayor de los cuales se ubica en el segmento anterior del lóbulo inferior derecho y mide 7 mm. No se observan focos de condensación ni signos de enfermedad intersticial. Superficies pleurales normales. La aorta ascendente mide 4.9 x 4.6 y la aorta descendente 3 x 3.3 cm. medidas a nivel de la bifurcación de la arteria pulmonar. El anillo valvular aórtico mide 2.7 cm, la porción sinusal 4.4 cm y la unión sinotubular 3.8 cm. Corazón de tamaño normal. Ateromatosis de arterias coronarias. Linfonodos hiliares y mediastínicos de tamaño normal.
Impresión diagnóstica: Nódulos pulmonares de aspecto tomográfico indeterminado. Dilatación de aorta ascendente.